Descripción de hallazgos:
Árbol traqueo-bronquial principal permeable. Traqueocele derecho de 14 mm. Engrosamiento septal liso y del intersticio axial. Opacidades en vidrio esmerilado de predominio central peribroncovascular, mayor en lóbulos superiores. Pequeño foco de relleno alveolar periférico en el segmento ápico-posterior del lóbulo superior izquierdo. Atelectasias pasivas basales subsegmentarias. Derrame pleural leve bilateral. Pericardio sin alteraciones. Corazón de tamaño normal. Grandes vasos mediastínicos de trayecto y calibre normales. Linfonodos mediastínicos e hiliares derechos levemente aumentados de tamaño, de hasta 15 mm. Esqueleto torácico sin lesiones traumáticas ni infiltrativas evidentes. Catéter venoso central derecho con extremo en aurícula derecha.

Impresión:
Signos de edema pulmonar. Opacidades en vidrio esmerilado que pueden tener origen inflamatorio-infeccioso o estar en contexto de edema. Derrame pleural bilateral leve asociado a atelectasias pasivas basales subsegmentarias. Pequeño foco de relleno alveolar periférico en el segmento ápico-posterior del lóbulo superior izquierdo.